TC de tórax
Hallazgos: Traquea y bronquios principales permeables. Pulmones de volumen y arquitectura normales, sin focos de condensación nódulos o masas. No se demostró lesiones óseas sospechosas. No observo adenopatías. Corazón y vasos del mediastino de calibre y trayecto normal. Imagen en ventana ósea demostró incurvación del extremo óseo y especialmente de los cartílagos costocondrales de la octava y novena costillas izquierdas, lo que determina prominencia del contorno de la pared torácica a este nivel.
Impresión: Sin hallazgos de significado patológico. Incurvación costo-condral baja a izquierda.